Tomografía computada de tórax

Hallazgos:
Vía aérea central y principal permeable. No se observan focos de condensación. Nódulo pulmonar sólido en el segmento lateral del lóbulo medio, que mide 5 mm (imagen 104). Otro pequeño nódulo sólido en el segmento basal lateral del lóbulo inferior derecho, que mide 4 mm (imagen 108). Nódulo sólido en el segmento basal lateral del lóbulo inferior izquierdo de 4 mm (imagen 113). Existen otras pequeñas densidades nodulares periféricas en ambos lóbulos superiores, que pueden corresponder a fenómenos de impactación mucosa, todas ellas menores a 4 mm. Superficie pleural y pericárdica sin alteraciones. Grandes vasos mediastínicos de calibre y trayecto conservados. Escasas placas de ateroma calcificadas en los vasos supraaórticos. Corazón de tamaño normal. No se observan adenopatías mediastínicas ni hiliares. Cambios degenerativos de la columna lumbar, sin lesiones destructivas. En T11 se observa un foco de aspecto no agresivo y esclerótico en el cuerpo vertebral de hasta 4 mm. Dilatación esofágica con abundante contenido líquido en su interior. Hernias posteriores en ambos hemidiafragmas.

Impresión:
Pequeños nódulos pulmonares sólidos bilaterales, de naturaleza indeterminada.